Tomografía computada de tórax
Descripción de hallazgos: Árbol tráqueo-bronquial principal permeable. Enfisema centrolobulillar y para septal bilateral. Atelectasias subsegmentarias a nivel de la língula. Dos nódulos pulmonares sólidos de 4mm en el segmento superior del lóbulo inferior izquierdo y en el segmento basal lateral del lóbulo inferior izquierdo. No se observa derrame pleural. Grandes vasos mediastínicos de trayecto y calibre normal. Ateromatosis cálcica a nivel del arco aórtico. Adenopatías paratraqueales, de la ventana aorto pulmonar, subcarinales e hiliares bilaterales. La adenopatía subcarinal mide 26mm en el eje corto y presenta necrosis central, la de la ventana aorto-pulmonar mide 15mm. adenopatias de 6 a 8 mm paratraqueales superiores. Corazón de tamaño normal. Lesión esclerótica en el cuerpo vertebral de T2 y otra en el cuerpo vertebral de T11. Línea venosa ingresando por vena subclavia derecha, con extremo distal a nivel de vena cava superior.
Impresión: Adenopatías mediastínicos e hiliares de aspecto de implantes secundarios. Lesiones escleróticas vertebrales de aspecto de implantes secundarios Nódulos pulmonares de naturaleza indeterminada. Enfisema bilateral. INFORME PACIENTE PROTOCOLO SEGÚN RECIST LESIONES TARGET Nº Órgano Subsitio Medidas (mm) 1 mediastino subcarinal 26 2 mediastino aortopulmonar 15 Sumatoria Total 41 LESIONES NO TARGET Nº Órgano Subsitio 1 mediastino paratraqueal superior, hilio derecho Presente Ä 2 pulmon lsi Presente Ä 3 pulmon lii Presente Ä 4 hueso vertebra T2 Presente Ä 5 hueso vertebra T11 Presente Ä LESIONES NUEVAS : Examen baseline